Tomografía computada de tórax
Hallazgos: Examen limitado por artefacto de respiración del paciente Árbol traqueo-bronquial principal permeable. Pulmones regularmente insuflados, con condensaciones - atelectásicas bibasales asociadas a derrame pleural bilateral. A derecha el derrame pleural se observa de bordes convexos, sin tabiques evidentes por este método de estudio. Grandes vasos mediastínicos sin alteraciones. Linfonodos mediastínicos de tamaño normal. Corazón aumentado de tamaño, leve derrame pericardico. En ventana ósea no se observan lesiones evidentes.
Impresión: Derrame pleural bilateral, mayor a derecha en dontre presenta signos de organización Leve derrame pericardico